Tomografía computada de tórax
Descripción de hallazgos: Árbol traqueo-bronquial principal permeable. Pulmones con múltiples pequeños focos de opacidad en vidrio esmerilado, algunos redondeados y que tienden a confluir y condensar, de distribución predominante periférica y también peribroncovascular, algo mayores a derecha. No se aprecian nódulos sospechosos. Superficies pleurales y pericardio sin alteraciones. Corazón de tamaño normal. Grandes vasos mediastínicos de trayecto y calibre normales. Linfonodos mediastínicos y axilares menores de 10mm. Esqueleto torácico sin lesiones infiltrativas. Osteocondrosis y cambios degenerativos en articulaciones acromioclaviculares y esternoclaviculares.
Impresión: Hallazgos tomográficos altamente sugerentes de neumonía por COVID-19.